TC de tórax

Hallazgos:
Árbol traqueo-bronquial principal permeable. Pulmones adecuadamente insuflados, sin imágenes de condensación. Nódulos calcificados benignos del lóbulo superior izquierdo (imagen 113 y 125). No han aparecido nódulos sospechosos. Superficies pleurales y pericardio sin alteraciones. Corazón de tamaño normal. Grandes vasos mediastínicos de trayecto y calibre normales. No se observan linfonodos mediastínicos ni axilares aumentados de tamaño. Esqueleto torácico sin lesiones infiltrativas ni traumáticas. Reservorio de quimioterapia en región pectoral derecha con extremo del catéter en la vena cava superior.

Impresión diagnóstica:
Examen sin evidencias de diseminación torácica.